TC DE TÓRAX

DESCRIPCIÓN DE HALLAZGOS:
Árbol traqueo-bronquial principal permeable. Nódulo en vidrio esmerilado de 6 mm en el segmento superior del LID (imagen 167). Nódulo sólido de 6 mm en el segmento basal lateral del LII (imagen 249) y nódulo de 3 mm en el segmento superior del lóbulo inferior izquierdo (imagen 190). No se observa imágenes de condensación. Cisura accesoria en el lóbulo inferior derecho, como variante anatómica. Pequeño quiste aéreo subpleural en el lóbulo inferior derecho de 7 mm, inespecífico. Superficies pleurales y pericardio sin alteraciones. Corazón de tamaño normal. Grandes vasos mediastínicos de trayecto y calibre normales. Dilatación de arterias bronquiales hasta 3 mm. No se observa linfonodos mediastínicos aumentados de tamaño. Esqueleto torácico sin lesiones traumáticas ni infiltrativas. En el manubrio esternal lateralizado a derecha se identifica una imagen de 9 mm hipodensa con bordes escleróticos, inespecífica, de aspecto no agresivo. Foco de enostosis en el cuerpo vertebral L3. Incurvación escoliótica de columna dorsal media de convexidad izquierda. Nódulos tiroideos hipodensos bilaterales, el de mayor tamaño de 8 mm en el lóbulo derecho. Hernia hiatal por deslizamiento.

IMPRESIÓN DIAGNÓSTICA:
Nódulos pulmonares bilaterales, uno de ellos subsólido, de carácter inespecífico. Se sugiere controlar en 6 - 12 meses. Hernia hiatal. Dilatación de arterias bronquiales. Nódulos tiroideos.